Hallazgos:
Aorta permeable y de calibre normal en todos sus segmentos, con algunas calcificaciones parietales, sin hematomas parietales ni flap de disección. No se observa signos de sangrado activo en el tórax. No se observa defectos de llene en el árbol arterial pulmonar compatibles con trombos. Tronco de la arteria pulmonar de calibre normal, mide 21 mm de diámetro. Cámaras cardiacas de tamaño conservado, con relación VD/VI < 1. Calcificaciones coronarias. Las venas yugulares son muy pequeñas, así como la vena innominada, el flujo de contraste llega a la vena cava superior a través del sistema hemiácigos - ácigos y hay algunas colaterales venosas pequeñas en el mediastino superior. Catéter venoso yugular derecho con extremo distal en la aurícula derecha. No se observa linfonodos mediastínicos aumentados de tamaño. Árbol traqueo-bronquial principal permeable. Tubo traqueal con extremo distal a 44 mm de la carina. Derrame pleural laminar derecho. Escaso neumotórax derecho. Tubo de pleurostomía con extremo distal en el espacio pleural del segmento posterior del LSD. Leve derrame pleural izquierdo hiperdenso. Atelectasias segmentarias basales de los lóbulos inferiores y el lóbulo medio. No se aprecia imágenes de condensación ni nódulos sospechosos. Mínimo enfisema paraseptal apical derecho. Cambios degenerativos de la columna dorsal baja con acuñamiento y fusión parcial de los cuerpos vertebrales de T8 y T9. Nódulos tiroideos hipodensos derechos de hasta 10 mm. Leve enfisema de partes blandas de la pared torácica anterior y lateral derecha.

Impresión diagnóstica:
Leve neumotórax derecho. Leve hemotórax izquierdo y derrame pleural laminar derecho. Signos de trombosis venosa crónica yugular interna bilateral y braquiocefálica izquierda. Nódulos tiroideos. Ateromatosis aortocoronaria.